TC de tórax

Hallazgos:
Árbol traqueo-bronquial principal permeable. Secreciones mucosas escasas. Pulmones adecuadamente insuflados, sin imágenes de condensación. Nódulos calcificados de 2 mm, benignos. Atelectasia lineales bibasales. Corazón de tamaño normal. Grandes vasos mediastínicos de trayecto y calibre normales. No se observan linfonodos mediastínicos aumentados de tamaño. Esqueleto torácico sin lesiones traumáticas ni infiltrativas evidentes.

Impresión diagnóstica:
Examen sin hallazgos patológicos.